INFORME DE TC DE TÓRAX
HALLAZGOS: Examen técnicamente adecuado, con buena opacificación de la arteria pulmonar y sus ramas. No se observan defectos de llene en el árbol arterial pulmonar compatibles con trombos. Tronco de la arteria pulmonar de 25 mm de diámetro. Cámaras cardiacas de tamaño conservado, con relación VD/VI < 1. Grandes vasos mediastínicos sin alteraciones. No se observan linfonodos mediastínicos aumentados de tamaño. Leve ateromatosis cálcica aórtica. Superficies pleurales y pericardio sin alteraciones. Árbol traqueo-bronquial principal permeable. Amputación del el bronquio lobar inferior izquierdo. Se ha agregado una gran condensación - atelectasia lobar inferior izquierda. Múltiples nódulos pulmonares sólidos bilaterales, de mayor tamaño y número que en examen previo, por ejemplo ha aparecido un nódulo en el lóbulo superior derecho de 10 mm de diámetro (imagen 68) y el ubicado en el segmento anterior del lóbulo superior derecho ha crecido, actualmente mide 38 mm (imagen 92) y antes media 19 mm. Esqueleto torácico sin lesiones. Múltiples nódulos hipodensos tiroideos bilaterales, el mayor de ellos de 28 mm a izquierda, sin cambios.
IMPRESIÓN DIAGNÓSTICA: Examen sin evidencias de tromboembolismo pulmonar. Gran condensación, - Atelectasia lobar inferior izquierda asociada a amputación del bronquio lobar inferior ipsilateral. Nódulos pulmonares sólidos compatibles con metástasis de primario conocido de mayor número y tamaño en examen previo. Leve ateromatosis cálcica aórtica. Nódulos tiroideos bilaterales hipodensos, sin cambios.